Tomografía computada de tórax
Descripción de hallazgos: Árbol traqueobronquial principal permeable. Engrosamiento difuso de las paredes bronquiales leve. Pulmones sin imágenes de condensación ni nódulos sospechosos. Pequeños nódulos calcificados pulmonares derechos, benignos. Superficies pleurales y pericardio sin alteraciones. Corazón de tamaño normal. Ateromatosis coronaria. Grandes vasos mediastínicos de trayecto y calibre normales. Ateromatosis aortica y de vasos supraaórticos, parcialmente calcificadas, incluyendo algunas placas calcificadas en la aorta ascendente. Linfonodos hiliar derecho y mediastínico calcificados. No se observa linfonodos aumentados de tamaño. Esqueleto torácico sin lesiones destructivas. Cambios degenerativos en columna dorsal. Tenues imágenes escleróticas de aspecto no agresivo en arcos costales bilaterales.
Impresión: Ateromatosis aortocoronaria.